TOMOGRAFÍA COMPUTADA DE TÓRAX
HALLAZGOS: Árbol traqueo-bronquial principal permeable. Pulmones adecuadamente insuflados, sin imágenes de condensación ni nódulos pulmonares mayores de 5 mm de aspecto sospechoso. Tenues opacidades peribroncovasculares en los segmentos basales apical y posterior del lóbulo inferior derecho, que puede corresponder a pequeños focos de bronquiolitis. No se identifica derrame pleural ni pericárdico. Corazón de tamaño normal. Grandes vasos mediastínicos de trayecto y calibre normales. No se observan linfonodos mediastínicos aumentados de tamaño. Esqueleto torácico sin lesiones traumáticas ni destructivas. Leve ginecomastia bilateral, linfonodos axilares bilaterales prominentes.
IMPRESIÓN: Tenues opacidades peribroncovasculares en el lóbulo inferior derecho, que puede corresponder a pequeños focos de bronquiolitis.